TC de tórax

Hallazgos:
Tráquea y árbol principal permeable. Pulmones hipoinsuflados. No se observan focos de condensación ni nódulos pulmonares mayores de 5 mm. Atelectasia parcial de los lóbulos inferiores. Leve a moderado derrame pleural bilateral, con densidad de agua, no complicado. No se observa neumotórax. Colección predominantemente hemática mediastínica anterior retroesternal de 7.5 x 3.5 x 10 cm, con áreas con densidad líquida y escaso aumento de atenuación del tejido adiposo circundante y discreto efecto de masa sobre el pericardio. No se observa signos de sangrado activo. No se observa neumomediastino. Grandes vasos mediastinicos de trayecto y calibre normal. Extensas placas ateromatosas aorticas y en vasos supraaórticos, sin variaciones. Ulcera penetrante en la aorta descendente, sin cambios. Corazón de tamaño normal. Leve derrame pericárdico hiperdenso, probablemente por contenido hemático en contexto postquirúrgico. No se observa linfonodos mediastinicos ni hiliares mayores de 10 mm. Espondilosis dorsal. Alambres de esternotomia continuos y bien alineados. No se observa área de dehiscencia de la esternotomía ni focos de osteólisis, tampoco colecciones en las partes blandas paraesternales. Clips mediastínicos. Quiste renal izquierdo, Bosniak III. Colelitiasis.

Impresión diagnóstica:
Colección hemática mediastínica retroesternal, según lo descrito, con escasos signos inflamatorios. Leve hemopericardio, posiblemente en contexto post-quirúrgico reciente. Leve a moderado derrame pleural bilateral, no complicado. Resto sin variaciones significativas.